TOMOGRAFÍA COMPUTADA DE TÓRAX
DESCRIPCIÓN DE HALLAZGOS: No se observa variaciones significativas con respecto a TAC previo de marzo de este año. Se observan numerosas bronquiectasias cilíndricas y varicosas en los lóbulos superiores, lóbulo medio y segmento lingular , con algunas imágenes de impactación mucosa. La imagen de atelectasia cicatricial del segmento medial de lóbulo medio tampoco presenta variaciones significativas así como algunas bandas cicatriciales en la língula. En el segmento basal posterior del lóbulo inferior derecho se observa algunas densidades centrolobulillares sugerentes de impactación mucosa de la vía aérea pequeña. Linfonodos mediastínicos paratraqueales sin variaciones significativas. Cámaras cardíacas de tamaño normal. Placas calcificadas en las paredes aórticas y en arterias coronarias. Dilatación de arterias bronquiales.